INFORME DE TC DE TÓRAX
HALLAZGOS: Árbol traqueo-bronquial principal permeable. Foco de condensación que compromete el segmento anterior de lóbulo superior izquierdo y la língula. Otras opacidades en vidrio esmerilado en la língula y en el lóbulo inferior izquierdo. Enfisema paraseptal y centrolobulillar aislado. Atelectasias bibasales. No se observa nódulos sospechosos. Leve derrame pleural bilateral, mayor a izquierda. No se observa derrame pericárdico. Corazón de tamaño normal. Ateromatosis cálcica de arterias coronarias. Grandes vasos mediastínicos de trayecto y calibre normales. Ateromatosis cálcica en el arco aórtico y aorta descendente. Esqueleto torácico sin lesiones traumáticas ni destructivas.
IMPRESIÓN: Neumonía en lóbulo superior izquierdo. Leve derrame pleural bilateral, mayor a izquierda. Enfisema pulmonar aislado. Ateromatosis aorto-coronaria.